Hallazgos: En el presente control, la masa mediastínica antero superior derecha presenta marcada disminución de su tamaño, midiendo 5 x 8,5 cm en los diámetros anteroposterior y transverso respectivamente. En el espesor de la masa han aparecido múltiples imágenes aéreas, siendo además atravesada por el bronquio del segmento anterior y del segmento apical del LSD, siendo traccionados y parcialmente estenosados. El bronquio del segmento medial del LM contacta en su aspecto medial el borde externo de la masa. Persiste obliteración de la rama arterial pulmonar para el lóbulo superior. Persiste circulación colateral por obstrucción de la vena cava superior, con circuito desde venas de la pared torácica hacia el sistema ácigos, venas renales y vena cava inferior. Se ha permeabilizado la vena subclavia derecha. Disminución de tamaño leve de la condensación del segmento posterior del LSD y marcada de las áreas en vidrio esmerilado del LM. Aumento de tamaño de linfonodos supraclaviculares izquierdos que mide 3.1 x 1.7 cm en este control y medía 12 x 10 mm. Esta adenopatía se asocia a signos sospechosos de trombosis de la vena subclavia a este nivel. Corazón de tamaño normal. No se observa derrame pericárdico.
Impresión: Disminución significativa de tamaño de la masa mediastínica, con leve retracción de bronquios segmentarios de LSD. Persistencia de la trombosis de la vena cava superior. Disminución de tamaño de foco de condensación del segmento posterior del LSD. Persisten signos trombosis de la vena subclavia izquierda, con repermeabilización de la vena subclavia derecha. Aumento de tamaño de adenopatía supraclavicular izquierda. Resto sin cambios significativos.